TC de tórax

Hallazgos:
Colección en la cavidad pleural derecha con lóculos a lateral y posterior, burbujas de gas, y realce lineal difuso de sus paredes, consistente con empiema. La superficie pleural izquierda no muestra derrame ni realce. Tráquea y bronquios principales permeables. Cicatrices pulmonares retractiles bilaterales con material de sutura. Atelectasia pasiva parcial del pulmón derecho en relación a la colección descrita. Burbujas de enfisema de las partes blandas de la pared torácica a derecha. Corazón y grandes vasos mediastínicos son de calibre y trayecto normal, linfoadenopatías hiliares derechas y subcarinales. En la cúpula hepática se observa una lesión focal hipervascular de 8 mm no caracterizable en este estudio.

Impresión diagnóstica:
Empiema pleural derecho. Enfisema de las partes blandas del hemitórax derecho. Adenopatías posiblemente reactivas en mediastino e hilio pulmonar derecho. Lesión focal hepática no caracterizable en este estudio.